Informe de TC de tórax

Descripción de hallazgos:
Se ha retirado drenaje que estaba ubicado a ese lado, y el trayecto por la pared torácica de este drenaje se encuentra hiperdenso y con algunas burbujas en su interior. Persisten múltiples adenopatías de la cadena mamaria interna derecha supradiafragmáticas y en la región axilar a derecha. El campo pulmonar izquierdo se encuentra bien insuflado y sin imágenes de condensación. La tráquea y ambos bronquios principales se encuentran permeables. Hay varias fracturas costales consolidadas a derecha.

Impresión:
Respecto a examen previo se observa aumento del contenido del gas en cavidad post neumonectomía a derecha. Se ha retirado el tubo de drenaje. Persisten extensas adenopatías de cadena mamaria interna y axilares a derecha.